Tomografía computada de tórax
Hallazgos: Tráquea y bronquios permeables, de calibre conservado. Leves cambios cicatriciales en la región apical del lóbulo superior derecho. No se observan focos de condensación ni nódulos mayores de 3 mm. No se observa derrame pleural. Grandes vasos de trayecto y calibre conservado. Corazón de tamaño normal. Pericardio sin alteraciones. Linfonodos hiliares y mediastínicos normales. Cambios quirúrgicos en la región cervical.
Impresión: Cambios quirúrgicos en la región cervical. No se observan otras alteraciones.